Tomografía computada de tórax

Hallazgos:
Aorta torácica de calibre y trayecto conservados en todos sus segmentos. No se observan flaps de disección ni dilataciones aneurismáticas. Ateromatosis con algunas placas calcificadas de la aorta y sus ramas coronarias. Segmento Medida (mm) Anillo valvular aórtico 28 Porción sinusal 42 Unión sino-tubular 38 Aorta ascendente 36 Istmo 25 Aorta descendente 22 Velos de la válvula aórtica no calcificados. La aorta ascendente no presenta calcificaciones . Tronco de la arteria pulmonar de 24 mm de diámetro. Corazón de tamaño normal. No se observa derrame pericardico. No se observan linfonodos mediastínicos aumentados de tamaño. No se visualiza el lóbulo tiroideo izquierdo. Hernia hiatal por deslizamiento con ascenso del fondo gástrico. Árbol traqueo-bronquial principal permeable. Parénquima pulmonar sin imágenes de condensación. Pequeños nódulos de 5 en el segmento anterior del LSD (imagen 60), de 3 mm en el lateral del lóbulo medio (imagen 108) y de 4 mm basal posterior del LID (imagen 160) Mínimo enfisema centrolobulillar biapical. No se observa derrame pleural. Esqueleto torácico sin lesiones óseas destructivas. Cambios degenerativos de la columna dorsal. No hay contacto directo de estructuras cardíacas, vasculares mayores de mediastino con la pared posterior del esternón, existiendo un plano de clivaje de adiposo bien delimitado a este nivel.

Impresión:
Dilatación leve de la porción sinusal de la raíz aórtica. Pequeños nódulos pulmonares de aspecto inespecífico Mínimo enfisema pulmonar Ateromatosis calcificada aortocoronaria. Hernia hiatal por deslizamiento.